TC de tórax

Hallazgos:
Arbol tráqueo bronquial principal permeable. No se observan focos de condensación. No se observan linfonodos mayores a 4 mm. en este estudio. Pleura y pericardio sin alteraciones. Corazón de tamaño conservado. Grandes vasos mediastínicos de trayecto y calibre normales. No se observa linfonodos mayores a 10 mm en mediastino. Linfonodos cervicales posteriores discretamente aumentados de tamaño. No se observa lesiones óseas destructivas.

Impresión:
Adenopatías cervicales. Sin evidencias de adenopatías intratorácicas.